INFORME DE TC DE TÓRAX
ANTECEDENTES CLÍNICOS: Estenosis aórtica, estudio preoperatorio. Hipotiroidismo, hipertensión arterial.
DESCRIPCIÓN DE HALLAZGOS: Vía aérea principal permeable. No se observa focos de condensación. Algunas opacidades reticulares y en vidrio esmerilado en los lóbulos inferiores y lóbulo medio, de predominio periférico, asociadas a leve dilatación bronquiolar. No se observa panalización. Quiste aéreo de 16 mm en el segmento basal lateral del lóbulo inferior izquierdo, inespecífico. No se observa nódulos sospechosos ni derrame pleural. Aumento de calibre de la aorta ascendente hasta 41 mm. Restantes vasos del mediastino de calibre conservado. No se observa placas ateromatosas que comprometan la raíz aórtica. Algunas placas calcificadas en la aorta ascendente distal y en el arco aórtico. Corazón de tamaño normal. Extensas calcificaciones en el plano valvular aórtico. Score de calcio de la válvula aórtica de 4167,5. No se observa adenopatías mediastínicas. Esqueleto torácico sin lesiones destructivas.
IMPRESIÓN DIAGNÓSTICA: Elementos de enfermedad pulmonar intersticial leve. Signos de valvulopatía aórtica. Dilatación de aorta ascendente. Ateromatosis aórtica.